Hallazgos:
Vía aérea central permeable. Grandes vasos mediastínicos de trayecto y calibre normal. Aterosclerosis aórtica. Pulmones bien insuflados, sin imágenes de condensación ni nódulos. No se observa derrame pleural. No se observa linfonodos mediastínicos aumentados de tamaño. Corazón de tamaño normal. Parte del tejido adiposo del abdomen se proyecta en la región del tórax anterior e inferior, sin embargo no se observa paso de contenido abdominal a través de un defecto en el diafragma.

Impresión diagnóstica:
Examen sin hallazgos significativos.